Informe de TC de tórax

Hallazgos:
Árbol traqueo-bronquial principal permeable. Pulmones adecuadamente insuflados, sin imágenes de condensación. Nódulo calcificado de 3 mm en el segmento basal posterior del lóbulo inferior izquierdo (imagen 241). Opacidad triangular subpleural basal posterior del lóbulo inferior izquierdo, que desaparece en posición prono, probablemente atelectasia subsegmentaria. No observo nódulos pulmonares sospechosos. Superficies pleurales y pericardio sin alteraciones. Corazón de tamaño normal. Grandes vasos mediastínicos de trayecto y calibre normales. No se observan linfonodos mediastínicos aumentados de tamaño. Esqueleto torácico sin lesiones traumáticas ni infiltrativas evidentes. Reservorio subcutáneo pared torácica superior izquierda cuyo catéter se interrumpe en situación extravascular a nivel del espacios infraclavicular izquierdo, observando un fragmento no conectado en la vena cava superior y aurícula derecha.

Impresión:
Examen sin evidencia de diseminación torácica. Aparente discontinuidad del catéter conectado a reservorio subcutáneo, se sugiere corroborar con radiografía de tórax.